TOMOGRAFÍA COMPUTADA DE TÓRAX
HALLAZGOS: Vía aérea principal permeable. Leve dilatación bronquial cilíndrica en el lóbulo inferior izquierdo. No se observa focos de condensación. Nódulo pulmonar sólido de 5 mm en el segmento basal lateral del lóbulo inferior izquierdo (195) y de 8 mm en el segmento basal anterior del lóbulo inferior derecho (221) No se observa derrame pleural ni nódulos pleurales. Vasos mediastínicos permeables, sin embargo, este estudio no angiográfico, se observa dilatación y contenido hipodenso en las ramas de la arteria pulmonar para el segmento medial del lóbulo medio, para los segmentos superior y basales posterior y lateral del lóbulo inferior derecho y basal anteromedial del lóbulo inferior izquierdo compatibles con trombos. El tronco arterial pulmonar de calibre normal. Placas de ateroma hipodensas parietales aórticas. Corazón de tamaño normal, no se observa derrame pericárdico. Calcificaciones coronarias. No se observaron adenopatías. Algunas imágenes hipodensas en los cuerpos vertebrales, inespecíficas. Hernias diafragmáticas posteriores con contenido adiposo.
IMPRESIÓN DIAGNÓSTICA: Nódulos pulmonares de naturaleza indeterminada. Tromboembolismo pulmonar bilateral segmentario de aspecto agudo sin signos de sobrecarga ventricular derecha. Ateromatosis aórtica y coronaria.